INFORME DE TC DE TÓRAX
HALLAZGOS: Árbol traqueo-bronquial principal permeable. Atelectásica lineal basal derecha. Derrame pleural bilateral mayor a izquierda. Corazón de tamaño normal. Pericardio sin alteraciones. Ascenso gástrico a través de mediastino posterior derecho con anastomosis con esófago cervical, permeable, sin colecciones adyacentes y leve aumento de atenuación del tejido circundante y algunas burbujas de gas en su interior. Se observa contenido heterogéneo en estómago ascendido. Grandes vasos mediastínicos de trayecto y calibre normales. Arteria pulmonar de 30 mm de diámetro, aorta ascendente de 38 mm y descendente de 25 mm de diámetro. Mínimas placas ateromatosas calcificadas en arco aórtico. No se observan linfonodos mediastínicos aumentados de tamaño. Moderada cantidad de enfisema de partes blandas en hemitórax derecho. Incidentalmente se observa una lesión hipodensa, en cuña, de aspecto isquémico en el tercio medial del bazo. Esqueleto torácico sin lesiones.
IMPRESIÓN DIAGNÓSTICA: Control de esofagectomía con ascenso gástrico y anastomosis cervical sin signos de complicación ni colecciones asociadas. Atelectasia basal derecha. Derrame pleural bilateral mayor a izquierda. Lesión esplénica de aspecto isquémico. Ateromatosis aórtica.